Hallazgos: Vía aérea principal permeable. Quistes enfisematosos aislados bilaterales. Nódulo parcialmente calcificado de 5 mm en segmento anteromedial del lóbulo inferior izquierdo (imagen 103, serie 2). Bandas atelectásicas posteriores bilaterales. No se observan imágenes de condensación. Superficies pleurales y pericardio sin alteraciones. Corazón de tamaño normal. Grandes vasos hiliares y mediastínicos de trayecto y calibre normal. No se observan linfonodos mediastínicos aumentados de tamaño. Esqueleto torácico sin evidencias de lesiones traumáticas o infiltrativas. Espondilosis dorsal.
Impresión: Leve enfisema. Nódulo parcialmente calcificado en lóbulo inferior izquierdo, de aspecto benigno.